TC de tórax
Antecedentes: Sepsis de foco pulmonar, inmunosupresión secundaria sin tratamiento. Se compara con tomografía del 21 de julio de 2017.
Hallazgos: Vía aérea principal permeable, con algunas secreciones en la tráquea y bronquio fuente izquierdo. Extensos focos de condensación que comprometen casi la totalidad de los lóbulos inferiores, mayores que en examen previo. Pequeña imagen aérea redondeada de 7 mm en el segmento basal posterior del lóbulo inferior izquierdo, que puede corresponder a cavitación inicial. En los lóbulos superiores, principalmente en los segmentos posteriores, destacan focos de condensación y opacidades nodulares mal definidas centrolobulillares, algunas con distribución en "árbol en brote". El foco de vidrio esmerilado de la región medial del lóbulo superior derecho actualmente corresponde a una cavidad de paredes delgadas, que mide aproximadamente 44 mm y está rodeada por vidrio esmerilado y pequeños focos de relleno alveolar. Derrame pleural laminar bilateral. Grandes vasos mediastínicos de calibre conservado. Calcificaciones parietales aórticas y en los troncos supraaórticos. Corazón de tamaño normal. Calcificaciones coronarias. Leve derrame pericárdico. Linfonodos mediastínicos levemente aumentados de tamaño hasta 11 mm en la región subcarinal. Sonda enteral avanzada a estómago. Catéter yugular derecho con extremo distal en aurícula derecha. Esqueleto torácico sin lesiones infiltrativas.
Impresión: Extensa neumonía multifocal, con una lesión cavitada en el lóbulo superior derecho. Entre las posibilidades diagnósticas considerar etiología tuberculosa. Derrame pleural laminar bilateral. Adenopatías mediastínicas. Ateromatosis aortocoronaria. Leve derrame pericárdico.